TC de tórax
Hallazgos: Árbol traqueo bronquial permeable. Leve engrosamiento bronquial difuso, sin cambios. Discreto enfisema pulmonar paraseptal en lobos superiores, estable. No se observa imágenes de condensación. Engrosamiento pleuropulmonar apical bilateral mayor a izquierda parcialmente calcificado, de aspecto cicatricial, sin cambios. El nódulo con patrón de calcificación benigna en el segmento ápico posterior del LSI (imagen 63), no muestra cambios. También existen otros pequeños nódulos pulmonares bilaterales calcificados benignos. Nódulo pulmonar en el segmento anterior del lóbulo superior derecho (imagen 170), con aspecto de linfonodo intrapulmonar, sin cambios. El nódulo peribronquial en el segmento lateral del lóbulo medio de 5mm (imagen 240), tampoco presenta cambios significativos. Fino retículo periférico bibasal, inespecífico y sin cambios. No se identifica derrame pleural. Pericardio sin alteraciones. Corazón de tamaño normal. Calcificaciones coronarias. Grandes vasos mediastínicos de trayecto y calibre normales. Calcificación mediastínica anterior, inespecífica. No se observa linfonodos mediastínicos aumentados de tamaño. Algunos linfonodos subcarinales parcialmente calcificados. Esqueleto torácico sin lesiones agresivas. Tercer arco costal anterior izquierdo con cambios de posible origen postraumático.
Impresión: Nódulos pulmonares bilaterales, estables. Nódulos calcificados bilaterales benignos. Ateromatosis coronaria.